TC de tórax
Hallazgos: Arbol tráqueo bronquial principal permeable. Enfermedad pulmonar difusa con elementos de fibrosis caracterizado por panal de distribución periférica predominante basal posterior asociado a bronquiolectasias por tracción. Se asocia a un foco de condensación periférico en segmentos basales del lóbulo inferior izquierdo. Nódulo calcificado paracisural en el lóbulo superior izquierdo. No se observa derrame pleural. Grandes vasos mediastínicos son de calibre y trayecto normal. Algunas calcificaciones parietales en cayado de la aorta y arterias coronarias. Corazón de tamaño normal. Linfonodos subcarinales e hiliares izquierdos aumentados de tamaño. Se observa una hiperostosis esquelética difusa y hepática en relación a cuerpos vertebrales T8 a T12. Dilatación de vía biliar extrahepática alcanza un diámetro de 9 mm. afinándose a distal sin identificar un factor obstructivo.
Impresión diagnóstica: Signos de fibrosis pulmonar con patrón UIP. Foco de condensación en segmento basal posterior izquierdo. Ateromatosis aórtica. Linfonodos aumentado de tamaño subcarinales e hiliares izquierdos. Dilatación de vía biliar extrahepática.